TC DE TÓRAX
DESCRIPCIÓN DE HALLAZGOS: Aorta torácica permeable y de calibre normal. Orígenes de los troncos supraaórticos permeables y de calibre normal. No se observa signos de sangrado activo en el tórax. Tronco de la arteria pulmonar de calibre normal, sin trombos en sus ramas principales. Corazón de tamaño normal. Pequeñas adenopatías paratraqueales superiores derechas, de 10 mm. No se observa derrame pleural ni pericárdico. Vía aérea principal permeable. Banda atelectásica cicatricial apicoposterior del lóbulo superior izquierdo. No se observa condensaciones ni nódulos sospechosos. Esqueleto torácico sin lesiones de carácter agresivo.